Tomografía computada de tórax

Hallazgos:
Árbol traqueo bronquial principal permeable. Se ha repermeabilizado el bronquio hacia el lóbulo medio, permitiendo la expansión de éste y no observándose la atelectasia descrita en el examen del 10 de septiembre del 2013. Importante reducción de las densidades peribroncovasculares y del engrosamiento septal descrito en examen previo, las cuales se distribuían en el hemotórax derecho en forma difusa, para ahora prácticamente no ser visible. Disminución de tamaño de la masa en el lóbulo superior derecho. La masa pulmonar predominante en el lóbulo superior derecho, que antes medía 37 mm y ahora mide 25 mm, persistiendo de aspecto espiculado. Existe otro pequeño nódulo de menor tamaño, visto también en examen previo, que antes medía 18 y ahora mide 17 mm, disminuyendo en su densidad. Persiste el foco de vidrio esmerilado en el lóbulo superior izquierdo sin variaciones. Ya no se observa las masas mediastínicos descritas en examen previo, persistiendo algunas adenopatías subcarinales e hiliares derechas. Con respecto a los grandes vasos estos persisten de morfología y tamaño normal. Tronco de la pulmonar en 29mm y han disminuido de tamaño en gran parte los trombos pulmonares descritos el 10 de septiembre, persistiendo defecto de llene en la arteria para el segmento basal posterior derecho. El resto impresionan repermeabilizados en este control. No se observa derrame pleural ni signos de neumotórax. Corazón de tamaño normal. Esófago de trayecto y calibre normal. No se observan lesiones óseas en la parrilla costal ni en columna torácica.

Impresión:
Importante disminución del compromiso neoplásico pulmonar con reexpansión de la atelectasia del lóbulo medio y disminución del tamaño de las masas descritas en examen previo. Signos de repermeabilización del tromboembolismo descrito con persistencia de compromiso de arterias de segmentos posteriores del lóbulo inferior derecho. Resolución del derrame pleural descrito.